Tomografía computada de tórax
Hallazgos: Hematoma intramural extendiéndose desde la arteria subclavia hasta unión toracoabdominal donde se transforma en disección clásica. No presenta variaciones con respecto a control previo. En el polo renal superior derecho se observa un área con menor concentración del medio de contraste en fase portal, compatible con región isquémica. Lo anterior se debe correlacionar con el hecho de que la arteria renal derecha, emerge desde el lúmen aórtico falso. No se identifica otra área de isquemia en órganos abdominales
Impresión diagnóstica: Hematoma intramural aortico tipo B con transformación a disección clásica en aorta abdominal. Signos de isquemia del polo renal superior derecho secundario a disección aórtica.